Hallazgos:
Tráquea y bronquios principales permeables. Secreciones traqueales y en bronquio fuente derecho. No se observan imágenes de condensación. Retículo subpleural bilateral con gradiente ápico basal, asociado a bronquiolectasias por tracción y elementos de panalización. Asocia también la presencia de opacidad en vidrio esmerilado de similar distribución con leve predominio basal. No se observan nódulos pulmonares mayores de 5 mm. Algunos nódulos calcificados, benignos. Moderado enfisema paraseptal y centrolobulillar mayor en lóbulos superiores. Pericardio sin alteraciones. No se observa derrame pleural. Grandes vasos mediastínicos de calibre y trayecto conservados. Escasas placas calcificadas en aorta y en arteria subclavia izquierda. Tronco de la arteria pulmonar mide 23 mm. Corazón de tamaño normal. Tenues placas cálcicas en vasos coronarios izquierdos. Adenopatías paratraqueales y subcarinales de hasta 12 mm. Esqueleto torácico sin lesiones infiltrativas evidentes. Lesión renal cortical derecha de 19 mm (5 UH) y hepática de 10 mm (0UH), que pueden corresponder a quistes.

Impresión diagnóstica:
Signos de enfermedad pulmonar intersticial con elementos de fibrosis, compatible con patrón UIP. Enfisema pulmonar moderado. Leve ateromatosis aortocoronaria y de vasos supraaórticos.